Hallazgos: Traquea y bronquios principales permeables, de grosor normal. Pulmones bien insuflados, sin imágenes de condensación. Se observan nódulos en los siguientes segmentos: Apicoposterior del LSI: 5 mm. Superior del LII: 4 mm Apical LSD: 5 mm. Posterior LSI: 4 mm. Atelectasias planas en ambas bases pulmonares. Leve derrame pleural derecho Linfonodos mediastínicos normales. Calcificaciones parietales aórticas. Corazón de tamaño normal. Imágenes de fractura costal derecha a nivel de T8, T9, T10, T11 y T12. Dudosa calcificación en glándula suprarrenal derecha.
Impresión diagnóstica: Fracturas costales derechas. Leve derrame pleural derecho. Bandas atelectásicas bibasales. Nodulos pulmonares de naturaleza indeterminada. Ateromatosis aortica.